TC de tórax

Hallazgos:
Árbol traqueo-bronquial principal permeable. Tubo traqueal con su extremo distal a 8 mm de la carina, insinuándose hacia el bronquio fuente derecho. Focos de condensación parcheados en los segmentos apical y posterior del lóbulo superior derecho y otros pequeños focos en el segmento lateral del lóbulo medio y lobulos inferiores, asociado a pequeñas opacidades centrolobulillares de predominio apicales y algunas imágenes en árbol en brote en el lóbulo superior ipsilateral. Derrame pleural leve bibasal, asociado a condensación en ambos lóbulos inferiores, identificándose en el lóbulo inferior derecho un área de menor realce respecto del parénquima adyacente. Pericardio sin alteraciones. Corazón de tamaño normal. Grandes vasos mediastínicos de trayecto y calibre normales. El tronco de la arteria pulmonar mide 22 mm. Existe una relación VD/VI<1 Se identifica en la rama segmentaria de la arteria pulmonar izquierda para el segmento basal lateral del LII un defecto de llene central, sospechoso de trombo. Adenopatía paratraqueal baja derecha de 14 mm en su eje mayor. Sonda enteral en esógafo torácico, con su extremo distal en cámara gástrica. Esqueleto torácico sin lesiones traumáticas ni infiltrativas evidentes.

Impresión:
Focos de condensación asociados a imagenes centrolobulillares compatible con proceso inflamatorio-infeccioso. Imagen sospechosa de trombo en rama segmentaria del LID (puede corroborarse con AngioTAC de torax). Inserción baja del extremo distal del tubo traqueal. Derrame pleural leve bilateral.